DESCRIPCIÓN DE HALLAZGOS:
Vía aérea principal permeable. No se observa focos de condensación. Nódulo de 3 mm en el segmento superior del lóbulo inferior derecho (imagen 232). Nódulo de 5 mm en el segmento basal medial del lóbulo inferior derecho (imagen 276). Nódulo de 4 mm en el segmento lingular superior (imagen 249). Nódulo de 5 mm en el segmento basal medial del lóbulo inferior derecho (imagen 401). Nódulo de 4 mm en el segmento basal posterior del lóbulo inferior izquierdo (imagen 410). Nódulo de 4 mm en el segmento basal ántero-medial del lóbulo inferior izquierdo (imagen 370). Nódulo de 5 mm en el segmento basal lateral del lóbulo inferior izquierdo (imagen 364). Nódulo de 3 mm en el segmento basal lateral del lóbulo inferior izquierdo (imagen 309). Tenue opacidad nodular en vidrio esmerilado en el segmento apical de lóbulo superior derecho de 8 mm (imagen 122). Superficies pleurales lisas. No se observa derrame pleural. Vasos del mediastino de calibre normal, permeables. Corazón de tamaño normal. No se observa adenopatías mediastínicas. No se observa lesiones infiltrativas del esqueleto torácico.

IMPRESIÓN DIAGNÓSTICA:
Nódulos pulmonares bilaterales de naturaleza indeterminada.